INFORME DE TC DE TÓRAX

DESCRIPCIÓN DE HALLAZGOS:
Vía aérea principal permeable, con engrosamiento difuso de pared bronquial. Enfisema paraseptal leve. Micronódulos centrolobulillares en vidrio esmerilado periféricos en los lóbulos superiores, de predominio a derecha. Vidrio esmerilado periférico bibasal, asociado a mínimo engrosamiento septal, sin bronquiectasias por tracción ni panal. Quiste aéreo pared fina de 10 mm en el lóbulo inferior izquierdo, inespecífico. No se observa focos de condensación ni nódulos pulmonares de carácter sospechoso. No se observa derrame pleural. Linfonodos mediastínicos paraaórticos, paratraqueales derechos y paracardíaco derecho aumentados de tamaño hasta 15 mm en el eje menor. Grandes vasos mediastínicos de calibre conservado. Calcificaciones parietales de la aorta. Corazón de tamaño normal. Leve cantidad líquido pericárdico. Calcificaciones en arterias coronarias. Sin lesiones óseas de carácter agresivo.

IMPRESIÓN:
Enfisema pulmonar y signos de bronquiolitis respiratoria asociada a tabaco. Vidrio esmerilado bibasal, que puede estar dado por fenómenos hipoventilatorios o corresponder a enfermedad pulmonar intersticial. Adenopatías mediastínicas. Leve derrame pericárdico. Ateromatosis aortocoronaria.